Tomografía computada de tórax

Hallazgos:
Examen técnicamente adecuado, con buena opacificación de la arteria pulmonar y sus ramas. Se identifican defectos de llene centrales en las ramas segmentarias para los segmentos anterior del lóbulo superior derecho y basal lateral del lóbulo inferior izquierdo. Tronco de la arteria pulmonar de 19 mm de diámetro. Cámaras cardiacas de tamaño conservado, con relación VD/VI < 1. Grandes vasos mediastínicos sin alteraciones. Placas ateroma parcialmente calcificados en el arco aórtico y origen de los vasos supraaórticos. Como variante anatómica se identifica el origen de la AC común izquierda del tronco braquiocefálico. No se observan linfonodos mediastínicos aumentados de tamaño. Moderado derrame pleural derecho. No se identifica derrame pleural izquierdo. Pericardio sin alteraciones. Árbol traqueo-bronquial principal permeable. Algunas bronquiectasias y bronquiolectasias por tracción. Moderado enfisema centrolobulillar y paraseptal de mayor cuantía en ambos lóbulos superiores. Bulla enfisematosa de 20 mm en el segmento anterior del lóbulo superior izquierdo. Opacidad pleuroparenquimatosa del segmento posterior del lóbulo superior derecho que invade hasta comprometer la pared torácica observándose lesiones líticas y con contenido de partes blandas en el tercer y, con mayor magnitud, del cuarto arco bronquial ipsilateral. No se identifican imágenes de condensación ni nódulos mayores de 6 mm. Atelectasias subsegmentarias bibasales, de mayor cuantía a derecha. Opacidades reticulares con compromiso subpleural de predominio en los lóbulos superiores, con algunas áreas de panalización. Imagen de aspecto quístico de 26 mm en el segmento basal lateral izquierdo. Espondilosis dorsal. El resto del esqueleto no presenta lesiones.

Impresión:
Signos de tromboembolismo pulmonar de aspecto agudo con compromiso de las arterias para los segmentos anterior de lóbulo superior derecho y basal lateral del lóbulo inferior izquierdo. Opacidad pleuroparenquimatosa de aspecto neoplásico del segmento posterior del lóbulo superior derecho que invade la pared torácica. Enfermedad pulmonar difusa con algunos elementos fibrosis. Moderado enfisema. Moderado derrame pleural derecho. Ateromatosis aórtica.